Informe de TC de tórax

Hallazgos:
Tráquea permeable. Engrosamiento difuso de paredes bronquiales. Bronquiectasias en el lóbulo inferior izquierdo. Secreciones en bronquios fuentes y, en mayor medida, en los bronquios lobares izquierdos. Disminución de volumen del pulmón izquierdo, especialmente del lóbulo inferior, con hiperinsuflación compensatoria del pulmón derecho. Mínimo enfisema paraseptal. No se observa nódulos sospechosos. Desviación del mediastino a izquierda. Leve derrame pleural bilateral. Corazón de tamaño normal. Leve derrame pericárdico. Grandes vasos mediastínicos de trayecto normal, permeables. Ateromatosis cálcica aórtica y de vasos supraaórticos. Arterias bronquiales prominentes, que se dirigen hacia el hilio pulmonar izquierdo. No se observa linfonodos mediastínicos aumentados de tamaño. Tiroides heterogénea, con algunos pequeños nódulos hipodensos. Esqueleto torácico sin lesiones traumáticas ni infiltrativas evidentes.

Impresión:
Disminución de volumen pulmonar izquierdo. Bronquiectasias en el lóbulo inferior izquierdo. Ocupación bronquial por secreciones, mayor a izquierda. Leve derrame pleural bilateral y leve derrame pericárdico. Ateromatosis aórtica y de vasos supraaórticos. Mínimo enfisema pulmonar.